TC de tórax
Hallazgos: Árbol traqueo-bronquial principal permeable. Leve engrosamiento de las paredes bronquiales. Atelectasia subsegmentaria lingular inferior asociada a bronquiectasias cilíndricas. Atelectasia en banda del lóbulo medio. No se observan imágenes de condensación ni nódulos sospechosos. Nódulo de 3 mm en el segmento basal posterior del lóbulo inferior derecho (imagen 213), sugerente impactación mucosa. Superficies pleurales y pericardio sin alteraciones. Corazón de tamaño normal. En el espesor del miocardio septo-apical del VI se identifica área hipodensa de densidad grasa. Calcificaciones en la región sinusal y aorta descendente. Grandes vasos mediastínicos de trayecto y calibre normales. El tronco de la arteria pulmonar mide 21 mm. No se observan linfonodos mediastínicos aumentados de tamaño. Tampoco hay evidencia de lesiones óseas de aspecto agresivo. En porciones visibles del abdomen destaca disminución de la densidad hepática y divertículos de colon sin signos de complicación.
Impresión diagnóstica: Atelectasia subsegmentaria lingular asociada a pequeñas bronquiectasias, de aspecto crónico. Signos inflamatorios de la vía aérea. Área hipodensa en la región septo-apical del VI, sugerente de secuela de infarto. Ateromatosis aórtica. Esteatosis hepática. Divertículos de colon.